Tomografía computada de tórax

Descripción de hallazgos:
Árbol tráqueo bronquial principal permeable. No se observa focos de condensación. Mínimas bandas atelectásicas bilaterales. No se observa nódulos mayores de 5 mm. Superficies pleurales y pericardio sin alteraciones. Corazón de tamaño normal. Grandes vasos mediastínicos de calibre y trayecto conservados. Dilatación de arterias bronquiales, las mayores desde la aorta descendente proximal, alcanzan 4 mm. Linfonodos paracardíacos derechos aumentados de tamaño hasta 10 mm. Esqueleto sin lesiones destructivas evidentes. Nódulo calcificado mamario derecho de 10 mm. Catéter central subclavio derecho con extremo distal en vena cava superior.

Impresión:
Adenopatías paracardíacas derechas. Dilatación de arterias bronquiales.